Tomografía computada de tórax

Descripción de hallazgos:
Árbol traqueo-bronquial principal permeable. Discreto aumento de tamaño del nódulo basal posterior derecho, actualmente mide 6 mm (imagen 276). Persisten dos nódulos pequeños izquierdos de 3 y 4 mm (im 212 y 215) No se observan focos de condensación. Finas bandas atelectásicas en los lóbulos inferiores y la língula. Superficies pleurales sin alteraciones. Corazón levemente aumentado de tamaño, sin derrame pericárdico. Calcificaciones en las coronarias. Grandes vasos mediastínicos de calibre trayecto conservado. Ateromatosis cálcica de del arco aórtico, aorta descendente y vasos supraaórticos. No se observan linfonodos mediastínicos aumentados de tamaño. Pequeño foco de enostosis en el quinto arco costal posterior derecho, sin cambios. No se observan lesiones óseas de aspecto agresivo. Leve dilatación esofágica. Pequeña hernia hiatal.

Impresión diagnóstica:
Discreto mayor tamaño del nódulo basal derecho. Ateromatosis aortocoronaria.